Hallazgos:
Vía aérea principal permeable. No se observa imágenes de condensación. Nódulo alargado previamente descrito en el segmento anterior de lóbulo superior derecho paracisural (imagen 144), sin cambios. Nódulo calcificado en el segmento lateral del lóbulo medio (imagen 163), benigno. Superficies pleurales y pericardio sin alteraciones. Grandes vasos mediastínicos de calibre conservado. Ateromatosis aórtica y coronaria. Corazón de tamaño conservado. No se observa linfonodos mediastínicos aumentados de tamaño. No se observa lesiones óseas destructivas en el esqueleto torácico. Hernia diafragmática posterior izquierda con contenido adiposo.

Impresión:
Nódulo pulmonar del lóbulo superior derecho sin cambios, pudiera corresponder a linfonodo intrapulmonar. Ateromatosis aortocoronaria.